Hallazgos: Vía aérea principal permeable. Bronquio para el segmento apical del lóbulo superior derecho con origen proximal en el bronquio fuente derecho, como variante anatómica. Lóbulo medio hipoplásico y cisura mayor derecha incompleta. Ha aparecido opacidad en vidrio esmerilado en el segmento apical del lóbulo superior derecho y otra pequeñas más tenues en el segmento apicoposterior del lóbulo superior izquierdo. Retículo subpleural periférico en el lóbulo inferior derecho, que persiste en adquisición en prono. Corazón de tamaño normal. Superficies pleurales sin alteraciones. Pericardio fino. Grandes vasos mediastínicos de trayecto y calibre normal. Placas de ateroma no calcificadas en aorta descendente. No se observa linfonodos mediastínicos mayores de 10 mm. Acuñamiento del cuerpo vertebral de T6, sin cambios. No se observa otras lesiones óseas traumáticas o destructivas en el esqueleto torácico. Reservorio de quimioterapia en región pectoral derecha con extremo distal del catéter en vena cava superior. Pequeño nódulo hipodenso tiroideo derecho, sin cambios.
Impresión diagnóstica: No se evidencia diseminación de primario conocido. Aparición de foco de vidrio esmerilado en lóbulos inferiores, mayor a derecha, inespecíficos, pueden ser de origen inflamatorio. Fino retículo subpleural basal derecho, no evidente en examen previo, considerar toxicidad por drogas.